Informe de TC de tórax
Hallazgos: Examen técnicamente adecuado, con buena opacificación de la arteria pulmonar y sus ramas. No se observan defectos de llene en el árbol arterial pulmonar compatibles con trombos. Tronco de la arteria pulmonar de 25 mm de diámetro. Cámaras cardiacas de tamaño conservado, con relación VD/VI < 1. Grandes vasos mediastínicos de trayecto y curso normal, con placas de ateroma calcificadas aorticas. No se observan linfonodos mediastínicos aumentados de tamaño. Superficies pleurales y pericardio sin alteraciones. Árbol traqueo-bronquial principal permeable. Campos pulmonares sin imágenes de condensación. Nódulo pulmonar de 3 mm en el segmento apical del lóbulo superior derecho, sin cambios respecto a examen previo. Esqueleto torácico sin lesiones traumáticas ni infiltrativas evidentes. Aumento de tamaño de la glándula tiroides, con algunas imágenes nodulares hipodensas de hasta 15 mm a izquierda.
Impresión: Examen sin evidencias de tromboembolismo pulmonar. Pequeño nódulo pulmonar derecho sin variaciones respecto a estudio previo. Bocio nodular. Ateromatosis cálcica aórtica.